Informe de TC de tórax

Antecedentes clínicos:
Neoplasia de colon. Quimioterapia. Se compara con tomografía enero de 2018.

Hallazgos:
Tráquea y bronquios permeables. Han aparecido tenues opacidades en vidrio esmerilado en las regiones superiores. No se observa aparición de nódulos sólidos ni focos de condensación. Superficies pleurales normales. Grandes vasos y corazón sin cambios. Linfonodos hiliares y mediastínicos de tamaño normal. Vía venosa en vena cava superior. Estructura ósea sin lesiones destructivas o infiltrativas.

Impresión:
Examen sin hallazgos sugerentes de diseminación en el tórax. Aparición de opacidades en vidrio esmerilado en las regiones superiores, con mayor probabilidad de origen inflamatorio.